Hallazgos:
Adecuada opacificación de la arteria pulmonar y sus ramas. El tronco pulmonar mide 2.7 cm No se observa defectos de llene sugerentes de trombos. Relación VD/VI menor a 1. Leve cardiomegalia. Calcificación de arterias coronarias. Aorta ascendente y descendente de calibre normal, elongada. Extensa enfermedad ateromatosa calcica de aorta toracica, con presencia de trombos murales irregulares, que protruyen al lumen aortico. En aspecto medial del arco aortico, imagen lineal hipodensa con contraste en su interio que protruye al lumen. Linfonodos en el espacio paratraqueal anterior y perivascular menores de 10 mm de diámetro. Árbol tráqueo-bronquial principal permeable. En el segmento lateral basal derecho se observa un nódulo de contornos irregulares de 16 mm de diámetro mayor. En el segmento superior del lobulo inferior izquierdo se observa un nódulo de 6 mm de base pleural. Leve engrosamiento del intersticio axial y peribroncovascular. Moderado derrame pleural bilateral, de predominio derecho. Esófago dilatado, con contenido, a nivel del esófago distal se observa un engrosamiento parietal concéntrico de 8 mm de al menos 2,7 cm de longitud. En cortes abdominales se observa leve a moderada dilatación de la vía biliar intra y extrahepática y formaciones quisticas hepaticas.

Impresión:
Examen negativo para TEP. Nódulo pulmonar basal derecho sospechoso de malignidad. La imagen descrita en arco aortico pudiera corresponder ulcera penetrante, correlacionar con antecedentes clinicos y de estimarse clínicamente necesario controlar según evolucion. Engrosamiento parietal esófago distal con dilatación esofágica proximal. Leve cardiomegalia. Extensa ateromatosis aortica. Leve a moderada dilatación de la vía biliar intra y extrahepática.